Descripción de hallazgos:
Árbol traqueobronquial principal permeable, con algunas secreciones en la tráquea. No se observan imágenes de condensación ni nódulos sospechosos. Distorsión de la arquitectura pulmonar, caracterizado por importante retículo y panal periférico de predominio basal bilateral, más marcado a derecha. Bronquiectasias por tracción bibasales. Superficies pleurales y pericardio sin alteraciones. Corazón de tamaño normal. Calcificación valvular aórtica, en el anillo mitral y de los vasos coronarios. Tronco de la arteria pulmonar mide 40 mm, con una relación arteria pulmonar/aorta mayor a 1. Aorta elongada de trayecto tortuoso, con placas de ateroma calcificadas en arco aórtico y aorta descendente. Adenopatía subcarinal de 11 mm, probablemente reactiva. No se observan otros linfonodos mediastínicos e hiliares mayores de 10mm. Irregularidad cortical del arco posterior de la 9ª costilla derecha, de aspecto secuelar traumático. Espondilosis dorsal. No se observan otras lesiones óseas traumáticas ni destructivas.

Impresión diagnóstica:
Enfermedad intersticial difusa con patrón de neumonía intersticial usual (UIP). Signos de hipertensión pulmonar. Ateromatosis cálcica aortocoronaria.